Hallazgos:
Árbol traqueo-bronquial principal permeable. No se observa imágenes de condensación ni nódulos. Bandas atelectásicas en segmento basal medial del lóbulo inferior derecho y en el segmento anteromedial del lóbulo inferior izquierdo. Superficies pleurales y pericardio sin alteraciones. Corazón de tamaño normal. Grandes vasos mediastínicos de trayecto y calibre normales. Placas de ateroma calcificadas en arco aórtico y aorta descendente. No se observan linfonodos mediastínicos aumentados de tamaño. Esqueleto torácico sin lesiones. Gran hernia hiatal, con ascenso del fondo y parte del cuerpo gástrico hacia el tórax. El hiato esofágico mide 36 mm. Numerosas lesiones focales hipodensas hepáticas, con aspecto de quistes. Pequeña lesión nodular ovalada con densidad de tejido adiposo de 12 mm intramuscular paravertebral dorsolumbar derecha, posiblemente lipoma.

Impresión:
Gran hernia hiatal. Ateromatosis aórtica.